TOMOGRAFÍA COMPUTADA DE TÓRAX

HALLAZGOS:
Examen técnicamente adecuado, con buena opacificación de la arteria pulmonar y sus ramas. No se observan defectos de llene en el árbol arterial pulmonar compatibles con trombos. Tronco de la arteria pulmonar de 29 mm de diámetro. Restantes grandes vasos mediastínicos de calibre normal. Ateromatosis aórtica de troncos arteriales supraaórticos. Corazón globalmente aumentado de tamaño, con relación VD/VI < 1. Adenopatías subaórticas de hasta 12 mm. Superficies pleurales y pericardio sin alteraciones. Árbol traqueo-bronquial principal permeable. Múltiples nódulos pulmonares bilaterales de distribución azarosa de hasta 25 mm, algunos de ellos cavitados. Atelectasia subsegmentaria del lóbulo medio. No se observan lesiones de aspecto destructivo del esqueleto torácico. Disminución de altura de algunos cuerpos vertebrales cervicales y espacios discales visibles, asociado a aumento de volumen de partes blandas prevertebrales. Nódulo mamario derecho de 11 mm con calcificaciones gruesas, de aspecto benigno. También se observan algunas calcificaciones gruesas en la mama izquierda. En los cortes visibles del abdomen se observa una masa retroperitoneal de aproximadamente 73 x 53 mm, de aparente origen pancreático.

IMPRESIÓN:
Sin evidencia de de tromboembolismo pulmonar. Masa retroperitoneal, parcialmente caracterizable en este estudio. Nódulos pulmonares bilaterales compatibles con metástasis. Adenopatías subaórticas de hasta 12 mm. Cardiomegalia.